TC de tórax

Hallazgos:
En el lecho vascular pulmonar no se observan defectos de llene que sugieran tromboembolismo. El tronco de la arteria pulmonar mide 29 mm. Corazón de tamaño normal. La relación ventrículo derecho-ventrículo izquierdo es menor de 1. Aorta torácica de trayecto y calibre conservado. Arterio-esclerosis aórtica. Dilatación de las venas del sistema ácigos y hemiácigos y las venas mamarias, secundario a una estenosis de la vena cava inferior. Linfonodos hiliares y mediastínicos de tamaño normal. No se observan lesiones óseas destructivas o fracturas. No hay colecciones o procesos expansivos en la pared torácica. Nódulo tiroídeo izquierdo de 2.2 cm. Hernia diafragmática posterior derecha con contenido adiposo y la porción superior del riñón derecho.

Impresión diagnóstica:
Examen negativo para tromboembolismo pulmonar. Estenosis de VCI. Hernia diafragmática posterior derecha sin signos de complicación. Nódulo tiroídeo izquierdo.